INFORME DE TC DE TÓRAX

HALLAZGOS:
Examen técnicamente adecuado, con buena opacificación de la arteria pulmonar y sus ramas. En las ramas arteriales inferior derecha e inferior izquierda y ramas segmentarias y subsegmentarias basal lateral y basal posterior derechas y basal posterior izquierda, se observan defectos de llene endovascular compatibles con trombos. Tronco de la arteria pulmonar de 26 mm de diámetro. Relación VD/VI < 1. Ambos valores en rango normal. Grandes vasos mediastínicos sin alteraciones. Linfonodos mediastínicos de tamaño normal. Corazón de tamaño normal. Superficies pleurales y pericardio sin alteraciones. Árbol traqueo-bronquial principal permeable. Pulmones adecuadamente insuflados. Opacidad triangular en el segmento basal posterior derecho, que pudiera corresponder a un foco atelectásico o isquémico.

IMPRESIÓN:
Hallazgos compatibles con tromboembolismo pulmonar bilateral. Pequeña opacidad pulmonar basal derecha que pudiera corresponder a un foco atelectásico o a un área de infarto.